TC de tórax

Descripción de hallazgos:
Grandes vasos mediastínicos de trayecto y calibre normal. Pulmones adecuadamente insuflados, sin imágenes de condensación. Múltiples nódulos pulmonares menores a 3 mm distribuidos difusamente, azarosamente en ambos campos pulmonares. No se observan linfonodos mediastínicos aumentados de tamaño. No se observa derrame pleural ni neumotórax. Silueta cardiaca de tamaño normal. No se observa derrame pericárdico. Cambios post quirúrgicos a nivel del cuello.

Impresión diagnóstica:
Múltiples nódulos pulmonares que como primera posibilidad corresponden a diseminación hematógena de enfermedad de base.